TC de tórax

Hallazgos:
Árbol traqueobronquial principal permeable. Sin imágenes de condensación. No se observan nódulos sospechosos. Pequeñas opacidades nodulares basales izquierdas, sin variaciones. Granuloma calcificado basal derecho. Superficies pleurales y pericardio sin alteraciones. Corazón de tamaño normal. Grandes vasos mediastínicos de calibre y trayecto normales. Leve ateromatosis aórtica calcificada. No se observa linfonodos mediastínicos aumentados de tamaño. Los linfonodos retrocrurales y cervicales inferiores descritos previamente no presentan variaciones. Esqueleto torácico sin lesiones infiltrativas evidentes. Nódulos tiroideos hipodensos bilaterales, sin cambios. Reservorio de quimioterapia en región pectoral izquierda, y catéter con extremo distal en vena cava superior.

Impresión:
Sin hallazgos sugerentes de diseminación en el tórax y sin cambios al comparar con estudio previo. Leve ateromatosis aórtica calcificada.